Descripción de hallazgos: En el territorio vascular pulmonar no se observan defectos de llene que sugieran trombos. El tronco de la arteria pulmonar es de calibre normal, mide 27 mm. Corazón de tamaño normal. La relación ventrículo derecho-ventrículo izquierdo es menor de uno. Aorta torácica de trayecto y calibre conservado. Vía venosa derecha con extremo en vena cava inferior. No se observan linfonodos hiliares o mediastínicos aumentados de tamaño. Tráquea y bronquios permeables. Granuloma calcificado en el lóbulo superior izquierdo. No se observan focos de condensación. Superficies pleurales normales. Nódulo tiroideo en el istmo de 12 mm.
Impresión: Examen sin hallazgos sugerentes de tromboembolismo pulmonar. Nódulo tiroideo.